Informe de TC de tórax

Hallazgos:
Vía aérea principal permeable. Atelectasia parcial del lóbulo medio y lóbulo inferior izquierdo y de gran parte del lóbulo inferior derecho. Derrame pleural bilateral moderado, mayor a derecha, este último presenta engrosamiento y realce de las hojas pleurales y contornos convexos, especialmente en la región superior. Imagen lineal hiperdensa en el receso costofrénico posterior derecho, inespecífica. Neumotórax leve derecho. Tubo pleural derecho con extremo distal en la región medial del tercio superior del espacio pleural. Grandes vasos mediastínicos permeables y de calibre conservado. Corazón de tamaño normal. No se observa derrame pericárdico. Linfonodos mediastínicos de tamaño normal. No se observa colecciones mediastínicas. Ascenso gástrico al tórax, con endoprótesis metálica desde el nivel superior del manubrio esternal hasta el nivel del diafragma. Sonda enteral avanzada a abdomen. Catéter yugular derecho con extremo distal en vena cava superior. Esqueleto torácico sin lesiones infiltrativas. Mínimo enfisema de partes blandas de la pared torácica.

Impresión diagnóstica:
Derrame pleural derecho moderado loculado, con caracteres tomográficos de exudado. Moderado derrame pleural izquierdo. Leve neumotórax derecho. Atelectasias bilaterales.